Hallazgos:
Masa central con densidad de partes blandas en el lóbulo medio de 33 x 39 x 37 mm. Amputa el bronquio segmentario medio y provoca atelectasia prácticamente global de este lóbulo No se observa derrame pleural. Grandes vasos mediastínicos de trayecto normal. El tronco de la pulmonar mide 38 mm. No se observa linfonodos mediastínicos aumentados de tamaño. Adenopatía paracardíaca de 20 mm Corazón de tamaño normal. Leve derrame pericárdico. En forma incidental se identifican dos nódulos tiroideos derechos de 25 y 29 mm de diámetro mayor, el último con extensión intratoracica.

Impresión:
Masa central en lobulo medio, con atelectasia global de éste. Adenopatía paracardíaca. Aumento de calibre de la arteria pulmonar. Leve derrame pericárdico. Nódulos tiroideos derechos, que se sugiere caracterizar con ecografía.